TC DE TÓRAX
HALLAZGOS: Traquea y bronquios principales permeables. Pulmones adecuadamente insuflados. No se observan focos de condensación ni nódulos. Vasos mediastínicos de calibre conservado. Calcificaciones parietales aórticas y de arterias coronarias. Arteria pulmonar mide 25 mm. Linfonodo paratraqueal derecho levemente aumentado de tamaño. Mide 7 mm. Corazón de tamaño normal. No se observa derrame pleural ni pericardico. Signos de espondilosis dorsal.
IMPRESIÓN: Ateromatosis aortica y coronaria.